TOMOGRAFÍA COMPUTADA DE TÓRAX
HALLAZGOS: Se ha retirado tubo de traqueostomía. Escasas secreciones traqueobronquiales. Leve menor amplitud traqueal subglótica en relación a posición de la traqueostomía previa, sin determinar estenosis significativa. Persisten atelectasias en los lóbulos inferiores mayor a izquierda. Significativa reducción de tamaño de las áreas de infarto pulmonar basales izquierdas. Resolución de atelectasia en lóbulo medio. Nódulo sólido subpleural de 6 mm segmento lateral del lóbulo medio, ya visible en estudio previo del 9 de junio. Persiste nódulo de 7 mm en lóbulo superior izquierdo y algunos nódulos cavitados en el segmento anterior del lóbulo superior derecho, sin cambios significativos. No se ha agregado derrame pleural. Corazón de tamaño normal. Calcificaciones en arterias coronarias. Arteria pulmonar de calibre normal. Aorta de calibre y trayecto normales, con placas de ateroma calcificadas en las paredes. Catéter subclavio derecho con extremo distal en vena cava superior. No se observa adenopatías mediastínicas ni axilares. No se han agregado lesiones óseas. Secuelas de fracturas costales derechas.
IMPRESIÓN DIAGNÓSTICA: Resolución casi completa del área de infarto pulmonar basal izquierda. Nódulos pulmonares bilaterales, que no han variado de tamaño respecto del control previo. Resto del examen sin variación.